Hallazgos: Tráquea y bronquios principales permeables. Pulmón derecho adecuadamente expandido. El pulmón izquierdo muestran parcial expansión post pleurostomía, con atelectasia de los segmentos apicoposterior y lingular del lóbulo superior y basales del lóbulo inferior. Mínimo engrosamiento septal liso en el pulmón derecho. Enfisema paraseptal sustancial, de predominio apical, con algunas bulas de hasta 28 mm en el ápice derecho y de 13 mm a izquierda. No se observan nódulos pulmonares de aspecto sospechoso. Atelectasias basales derechas. Quiste enfisematoso en el lóbulo inferior derecho de 9 mm. Tubo de drenaje pleural que ingresa por la pared torácica izquierda y cuyo extremo distal está situada en el aspecto medial apical de la cavidad pleural. Las superficies pleurales impresionan sin alteraciones evidentes. Líquido pleural laminar izquierdo. Grandes vasos mediastínicos de calibre y trayecto conservados. Corazón de tamaño normal. No se identifica derrame pericárdico. No hay presencia de adenopatías mediastínicas.
Impresión: Neumotórax izquierdo tratado con pleurostomía, con signos de reexpansión parcial del pulmón izquierdo. Enfisema paraseptal sustancial bilateral. Mínimo derrame pleural izquierdo.